Tomografía computada de tórax
Descripción de hallazgos: Vía aérea principal permeable. No se observa focos de condensación ni nódulos pulmonares sospechosos. No se observa derrame pleural. Grandes vasos mediastínicos de calibre conservado. Placas de ateroma calcificadas parietales en troncos supraaórticos y aorta, que comprometen la porción distal del arco y la aorta descendente; en particular, no se observa placas calcificadas en la aorta ascendente. Corazón de tamaño normal. Calcificaciones en arterias coronarias. Linfonodos mediastínicos de tamaño normal, algunos parcialmente calcificados. Pequeña hernia hiatal por deslizamiento
Impresión: Ateromatosis cálcica aórtica y de arterias coronarias según lo descrito.